TC de tórax
Antecedentes clínicos: IAM con supra-desnivel del ST. Observación neumonía.
Hallazgos: Vía aérea principal permeable. Engrosamiento de las paredes bronquial difuso principalmente en los segmentos basales. Condensación de los segmentos basales del lóbulo inferior izquierdo y múltiples pequeños focos de condensación peribronco-vasculares y periféricos en el lóbulo superior izquierdo y, en menor medida, en el lóbulo inferior derecho. Bandas atelectásicas en el lóbulo inferior derecho. Corazón de tamaño normal. Stent en arteria circunfleja. Ateromatosis calcificada coronaria. No se observa derrame pleural. Pericardio fino. Grandes vasos mediastínicos de calibre y trayecto normal. No se observan linfonodos mediastínicos mayores de 10 mm de diámetro. Espondilosis dorsal, no se observan otras lesiones óseas traumáticas ni destructivas en el esqueleto torácico. Hígado aumentado de tamaño, con disminución difusa de la densidad, compatible con esteatosis.
Impresión: Hallazgos compatibles con neumonía multifocal. Ateromatosis coronaria.